Informe de TC de tórax
Hallazgos: Árbol tráqueo bronquial principal permeable. Secreciones en la tráquea. Engrosamiento bronquial bilateral. Enfisema pulmonar centrolobulillar y paraseptal. No se observan imágenes de condensación. Persisten sin cambios los nódulos pulmonares bilaterales, de 4 mm en el LM (imagen 148) y de 3 mm en el LSI (imagen 46). No han aparecido nuevos nódulos sospechosos. Se mantienen sin variaciones los cambios de aspecto fibro - cicatricial descritos. No se observa derrame pleural ni pericárdico. Corazón de tamaño normal. Grandes vasos mediastínicos de trayecto y calibre conservados. Placas de ateroma en la pared aórtica. No se observan linfonodos mediastínicos aumentados de tamaño. Leve acuñamiento anterior del cuerpo vertebral de D7, sin cambios.
Impresión: Control de nódulos pulmonares bilaterales, sin cambios respectos a estudio previo. Enfisema pulmonar. Aterosclerosis aórtica.